HALLAZGOS: Tráquea y bronquios permeables, de calibre conservado. En el parénquima pulmonar se observan 4 nódulos, uno de ellos ubicado en el segmento anterior del lóbulo superior derecho de 3 mm, otro en el segmento lateral del lóbulo medio de 6 mm. El nódulo de mayor tamaño se ubica en el segmento basal anterior del lóbulo inferior derecho, mide 8 mm y se observa un nódulo de 3 mm en el segmento anterior del lóbulo superior izquierdo. No se observan focos de condensación. Superficies pleurales normales, sin derrame o engrosamientos patológicos. Grandes vasos mediastínicos de calibre normal. Elongación y arterioesclerosis aórtica. Corazón de tamaño normal. Pericardio sin alteraciones. Linfonodos hiliares y mediastínicos de tamaño normal. Reacción perióstica en el aspecto lateral de la séptima costilla derecha con leve esclerosis ósea asociada. Cambios degenerativos de columna dorsal.
IMPRESIÓN: Nódulos pulmonares de mayor tamaño a derecha, sospechosos de implantes secundarios. Leve esclerosis y reacción perióstica en la séptima costilla derecha, hallazgo inespecífico.